Tomografía computada de tórax

Hallazgos:
Artefacto por movimiento respiratorio. Árbol traqueobronquial principal permeable. Parénquima pulmonar sin imágenes de condensación. Tres nódulo sólido de 4 mm en el segmento medial del LM (Imagen 169, 185 y 191). Nódulos pulmonares sólidos izquierdos (Imágenes 96, 119 y 175) el mayor de 6 mm (175). Los nódulos descritos presentan características de posible linfonodo. Superficies pleurales y pericardio sin alteraciones. Corazón de tamaño normal. Grandes vasos mediastínicos de trayecto y calibre normales. No se observa linfonodos mediastínicos aumentados de tamaño. Linfonodo epipericárdico derecho de 7 mm. No se aprecia lesiones óseas traumáticas ni destructivas. Las imágenes de abdomen superior muestran cálculo calcificado en la vesícula, y un nódulo en la glándula suprarrenal izquierda con densidad espontánea de 1 UH.

Impresión:
Nódulos pulmonares bilaterales menores de 6 mm, con aspecto de posibles linfonodos. Colelitiasis. Adenoma suprarrenal izquierdo.